TC de tórax

Hallazgos:
Tráquea y bronquios principales permeables y de calibre conservado y de las arterias coronarias. Aorta de calibre y trayecto conservado con múltiples placas de ateroma calcificados. Tronco de la arteria pulmonar prominente, alcanza hasta 32 mm. Enfisema centro lobulillar de predominio en lóbulos superiores. Persiste atelectasia de los segmentos basales del lóbulo inferior izquierdo, sin variaciones significativas. Derrame pleural izquierdo con engrosamiento pleural espontáneamente hiperdenso de similares características que en estudio previo. Corazón de tamaño normal levemente desplazado hacia la izquierda. No se observan adenopatías mediastínicas mayores a 10 mm. Nódulo de 2 mm. basal lateral del lóbulo inferior derecho, sin cambios con estudio previo. Aneurisma sacular de la aorta a nivel del istmo, sin variaciones significativas.

Impresión:
Enfisema pulmonar leve. Atelectasia parcial del lóbulo inferior izquierdo, sin variaciones significativas. Signos de pleurodesis y derrame pleural leve izquierdo, sin cambios significativos. Pequeño nódulo pulmonar derecho, sin variaciones y con estudio previo.